ANTECEDENTES CLINICOS: Ca colédoco recidivado. Se compara con tomografía de tórax del 12/12/2015. HALLAGOS: Árbol tráqueo bronquial principal permeable. Ascenso del hemidiafragma izquierdo. No se identifica foco de condensación. No se observa nódulos mayores de 4 mm. Superficies pleurales y pericárdica sin alteraciones. Corazón de tamaño normal. Grandes vasos mediastínicos de trayecto y calibre conservado. No se observa linfonodos mediastínicos mayores de 10 mm de diámetro menor. Esqueleto torácico sin alteraciones óseas traumáticas ni destructivas evidentes.

Impresión:
Examen sin evidencias de diseminación de primario conocido en el tórax.